TC de tórax
Hallazgos: Vía aérea principal permeable. Atelectasia subsegmentaria en língula inferior. Nódulo calcificado de 4 mm en segmento apical derecho, inespecífico. No se observan imágenes de condensación. Superficies pleurales y pericardio sin alteraciones. Corazón de tamaño normal. Grandes vasos mediastínicos e hiliares de trayecto y calibre normal. Placa de ateroma calcificada en la aorta y arteria coronaria descendente anterior. Linfonodo epipericárdico de 5 mm. No se observan otros linfonodos mediastínicos aumentados de tamaño. Esqueleto torácico sin evidencias de lesiones traumáticas ni infiltrativas. Leve espondilosis dorsal.
Impresión: Ateromatosis aórtica y coronaria.